Tomografía computada de tórax
Descripción de hallazgos: Tubo endotraqueal en situación baja, a 8 mm de la carina, con extremo distal insinuado en el bronquio fuente izquierdo. Focos de condensación que comprometen la totalidad del LII y el segmento basal posterior del LID. No se observan nódulos sospechosos. No se observa derrame pleural ni neumotórax. Corazón aumentado de tamaño, a expensas de crecimiento de las cavidades derechas. Leve derrame pericáardico. Leve dilatación del tronco de la arteria pulmonar. Mide 31 mm. No se observan linfonodos mediastínicos mayores a 10 mm. Fracturas de aspecto reciente del 3°, 5° y 6° arco costal anterior izquierdos y del 5° y 6° arco costal anterior derecho. Dependiendo de la glándula suprarrenal izquierda , se identifica una masa sólida, bien delimitada, heterogénea, con áreas de tejido adiposo, que mide 59 mm de diámetro mayor
Impresión: Focos de condensación del lóbulo inferior izquierdo y del segmento basal posterior del lóbulo inferior derecho. Cardiomegalia. Leve derrame pericárdico. Masa suprarrrenal izquierda. Se sugiere evaluar dirigidamente.. Fracturas costales bilaterales de aspecto reciente.